Tomografía computada de tórax
Descripción de hallazgos: Árbol traqueobronquial principal permeable. Focos de condensación y algunos pequeños focos de atenuación en vidrio esmerilado en los segmentos basales de ambos lóbulos inferiores, con respecto sub pleural y otro pequeño foco en el segmento lateral del lóbulo medio. No se identifican nódulos pulmonares sospechosos. Superficial pleural y pericardio sin alteraciones. Corazón de tamaño aumentado. Aumento del calibre del tronco de arteria pulmonar, mide 33 mm. No identifico linfonodos mediastínicos aumentados de tamaño. Esqueleto torácico sin evidencia de lesión agresiva.
Impresión: Focos de condensación bibasales y del lóbulo medio, de posible origen inflamatorio infeccioso. Cardiomegalia. Aumento del calibre del tronco de la arteria pulmonar, que puede estar en contexto de hipertensión pulmonar.